Informe de TC de tórax

Hallazgos:
Examen técnicamente adecuado, con buena opacificación de la arteria pulmonar y sus ramas. Se observan defectos de llene compatibles con trombos en todas las ramas segmentarias del pulmón derecho con compromiso de la arteria interlobar, y ramas segmentarias al segmentos ápicoposterior, anterior y lingular del lóbulo superior izquierdo y basal anteromedial del lóbulo inferior izquierdo. Tronco de la arteria pulmonar de 25 mm de diámetro. Cámaras cardiacas de tamaño conservado, con relación VD/VI < 1. Grandes vasos mediastínicos sin alteraciones. No se observan linfonodos mediastínicos aumentados de tamaño. Superficies pleurales y pericardio sin alteraciones. Árbol traqueo-bronquial principal permeable. Pulmones adecuadamente insuflados. Nódulo sólido del segmento superior del lóbulo inferior derecho de 17mm, el cual rodea un bronquio subsegmentario. Dos nódulos poligonales, uno del lóbulo inferior derecho y otro cisural, en la cisura mayor, de 5mm, que impresionan como linfonodos. Esqueleto torácico sin lesiones traumáticas ni infiltrativas evidentes. En cortes de hemiabdomen superior se observa nódulo hipodenso renal derecho de 18mm, que presenta densidad quística, signos de gastrectomía parcial y gastroyeyuno-anastomosis, adenopatías precava en el aspecto posterior de la porta principal de hasta 19mm de diámetro menor. Contenido denso en declive en la vesícula biliar, podría corresponder a microcálculos o a barro denso.

Impresión:
Tromboembolismo pulmonar reciente que compromete la arteria interlobar y ramas segmentarias de ambos pulmones, sin sobrecarga derecha. Nódulo pulmonar sólido sospechoso del lóbulo inferior derecho. Adenopatías precava.